INFORME DE TC DE TÓRAX

HALLAZGOS:
Árbol tráqueo-bronquial principal permeable. Pulmones bien insuflados, sin imágenes de condensación ni nódulos. Pequeños focos perifericos en vidrio esmerilado en segmento anterior del lóbulo superior derecho. Derrame pleural laminar bilateral. Placa pleural calcificada anterior al lóbulo superior derecho. Grandes vasos mediastínicos de trayecto y calibre normal. Placas de ateroma calcificadas en aorta torácica y arteria coronaria izquierda. No se observa linfonodos mediastínicos aumentados de tamaño. Linfonodo pretraqueal inferior calcificado y algunos linfonodos retrocrurales y paraesofágicos. Corazón de tamaño normal alto. Esqueleto torácico sin alteraciones.

IMPRESIÓN:
Examen sin evidencia de diseminación torácica de su enfermedad de base. Focos de atenuación en vidrio esmerilado posiblemente de origen inflamatorio infeccioso. Placa pleural calcificada. Ateromatosis cálcica coronaria y de aorta torácica.